Informe de TC de tórax

Hallazgos:
Tráquea y bronquios principales de calibre conservado. Nódulo pulmonar ubicado en segmento anterior del lóbulo superior izquierdo y nódulo del segmento superior del lóbulo inferior izquierdo, sin cambios respecto a examen previo. La masa mediastínica anterior ha aumentado levemente de tamaño, actualmente mide 18 cm en el eje transverso. Su estructura persiste heterogénea con áreas de menor captación del medio de contraste, algunas calcificaciones aisladas y rechazo de estructuras vasculares adyacentes. El cateter de quimioterapia tiene su extremo distal en el tronco venoso braquiocefálico izquierdo, el cual posiblemente está trombosado (no se observa medio de contraste en su trayecto). Leve aumento del derrame pericárdico al comparar con estudio anterior. No se identifican linfonodos mediastínicos aumentados de tamaño. Grandes vasos de calibre conservado. Corazón de tamaño normal. Barra de estabilización y tornillos transpediculares en la región dorso lumbar.

Impresión:
Neoplasia de mediastino anterior con leve aumento de tamaño respecto a examen previo. Nódulos pulmonares izquierdo, sin cambios significativos. Leve aumento del derrame pericárdico.